Informe de TC de tórax

Descripción de hallazgos:
Examen con marcado artefacto de movimiento respiratorio, que degrada la calidad del estudio. Se obtiene adecuado contraste de arteria pulmonar y sus ramas principales. No se observa defectos de llene sugerentes de trombos. Tronco de la arteria pulmonar de calibre normal. Corazón de tamaño conservado, con una relación VD-VI menor a uno. Aorta torácica de calibre normal, con algunas placas de ateroma calcificadas parietales. Linfonodos mediastínicos de tamaño normal, algunos calcificados en la región paratraqueal derecha. Vía aérea central permeable. Algunas bronquiectasias cilíndricas en la língula. Pequeño foco de condensación periférico en el segmento lingular inferior. Leve enfisema centrolobulillar bilateral. No se observa derrame pleural ni neumotórax. Pequeños nódulos tiroideos bilaterales. Hernias diafragmáticas posteriores bilaterales con contenido adiposo. Cambios degenerativos y marcada incurvación escoliótica de columna dorsolumbar.

Impresión:
Examen sin evidencias de tromboembolismo pulmonar. Bronquiectasias y pequeño foco de condensación en língula. Enfisema pulmonar. Ateromatosis cálcica aórtica.